Informe de TC de tórax
Descripción de hallazgos: Tráquea y bronquios principales permeables. Pulmones adecuadamente insuflados. No se observa focos de condensación pulmonar. Nódulo pulmonar sólido de 9 mm en el segmento basal lateral del lóbulo inferior izquierdo (imagen 213). Pequeña atelectasia subsegmentaria en el segmento lingular inferior. Superficie pleural y pericárdica sin alteraciones evidentes. Corazón de tamaño normal. Grandes vasos mediastínicos de trayecto y calibre normales. No se observa linfonodos mediastínicos ni hiliares mayores de 10 mm. No se observa lesiones óseas infiltrativas.
Impresión: Nódulo pulmonar basal izquierdo, de naturaleza indeterminada.